INFORME DE TC DE TÓRAX
HALLAZGOS: No se observa nódulos pulmonares. El árbol traqueobronquial principal se observa permeable. Las estructuras vasculares mediastínicas no presentan alteraciones. No observo linfonodos mediastínicos aumentados de tamaño. Corazón de tamaño dentro de rangos normales. No observo derrame pleural.